TC DE TÓRAX

DESCRIPCIÓN DE HALLAZGOS:
Tráquea y bronquios permeables, de calibre normal. Nódulo de 3 mm en el lóbulo medio (imagen 90) y nódulo de 3 mm en el lóbulo superior izquierdo (imagen 73). No se observan focos de condensación. No se observa derrame pleural. Grandes vasos del mediastino de trayecto y calibre conservado. Ateroesclerosis aórtica y de arterias coronarias. Corazón de tamaño normal. Linfonodos hiliares y mediastínicos de tamaño normal.

IMPRESIÓN DIAGNÓSTICA:
Dos pequeños nódulos pulmonares de naturaleza indeterminada.